Hallazgos:
Artefacto por movimiento respiratorio, mayor en las bases, que disminuye la calidad de imagen. Vía aérea principal permeable. Opacidades en vidrio esmerilado y condensaciones pequeñas en la regiones posteriores de los pulmones, mayores en los lóbulos inferiores, que no han variado significativamente. Pequeña imagen quística aérea de pared fina en el segmento basal anteromedial del lóbulo inferior izquierdo. Pequeños nódulos pulmonares menores de 6 mm, sin cambios. No se observa derrame pleural ni neumotórax. Gran nódulo tiroideo derecho, heterogéneo, que determina desplazamiento de la tráquea hacia contralateral, sin cambios. Grandes vasos mediastínicos permeables y de calibre normal. Placas de ateroma calcificadas y no calcificadas parietales en aorta descendente. Corazón de tamaño normal, no se observa derrame pericárdico. Catéteres centrales derechos con extremos en vena cava superior. Dos sondas enterales avanzadas a abdomen. Adenopatía paratraqueal inferior derecha de 13 mm. Sin lesiones óseas de carácter agresivo.

Impresión:
Opacidades pulmonares de lóbulos inferiores, sin cambios. Nódulo tiroideo derecho. Adenopatía paratraqueal inferior derecha. Ateromatosis aórtica.